Tomografía computada de tórax
Hallazgos: Árbol traqueo-bronquial principal permeable. Pulmones sin imágenes de condensación ni nódulos sospechosos. Superficies pleurales y pericardio sin alteraciones. Corazón de tamaño normal. Grandes vasos mediastínicos de trayecto y calibre normales. No se observa linfonodos mediastínicos aumentados de tamaño. Esófago torácico poco distendido, sin alteraciones periesofágicas. No se observa neumomediastino ni colecciones mediastínicas en este estudio no contrastado. Esqueleto torácico sin lesiones traumáticas ni infiltrativas evidentes. Signos de daño hepático crónico e hipertensión portal.